Informe de TC de tórax
Antecedentes: CA de colon etapa IV.
Descripción de hallazgos: Tráquea y bronquios permeables. Los nódulos pulmonares se observan de similar tamaño del estudio previo con variaciones no mayores de 1 mm, sin embargo algunos de ellos presentan contornos menos definidos y áreas de menor densidad que pueden corresponder a necrosis. No se observa aparición de otros nódulos. Cambios quirúrgicos bilaterales. Imágenes quísticas del espacio aéreo en el pulmón derecho sin cambios No se observa derrame pleural. Aorta torácica y arteria pulmonar de calibre conservado. Vía venosa con extremo en vena cava superior. Corazón de tamaño normal. No se observan adenopatías hiliares o mediastínicas. Lla lesión nodular pectoral izquierda ha disminuido de tamaño, medía 36 mm y actualmente mide 22 mm. Estructura ósea sin lesiones destructivas o infiltrativas.
Impresión: Nódulos pulmonares de similar tamaño que en el estudio anterior. Disminución de tamaño de la masa pectoral izquierda.